Informe de TC de tórax
Descripción de hallazgos: Árbol traqueo-bronquial principal permeable. Nódulos pulmonares bilaterales, de distribución aleatoria. El nódulo de mayor tamaño en el segmento superior del lóbulo inferior derecho, de 17 mm en el examen anterior, mide 14 mm (imagen 180). Otros nódulos han disminuido de tamaño entre 1-2 mm; por ejemplo, de 14 a 12 mm en el segmento basal posterior del lóbulo inferior derecho (imagen 267), de 8 a 6 mm en el segmento posterior del lóbulo superior derecho (imagen 189) y de 7 a 6 mm en el segmento anterior del lóbulo superior derecho (imagen 210). Otros pequeños nódulos del segmento posterior del lóbulo superior derecho ha disminuido de tamaño y se han cavitado. Nódulos agrupados "en banda" en el segmento basal posterior del lóbulo inferior derecho, sin variaciones. Leve enfisema pulmonar de predominio paraseptal en los lóbulos superiores. Superficies pleurales y pericardio sin alteraciones. Corazón de tamaño normal. Grandes vasos mediastínicos de trayecto y calibre normales. Reservorio de quimioterapia en la región pectoral derecha con extremo distal en vena cava superior. No se observan linfonodos mediastínicos mayores de 10 mm. Adenopatía paracardíaco derecho de 8 mm, sin cambios significativos. Esqueleto torácico sin lesiones traumáticas ni destructivas.
Impresión diagnóstica: Nódulos pulmonares bilaterales compatibles con implantes secundarios, la mayoría ha disminuido de tamaño respecto de estudio previo. Leve enfisema pulmonar.